INFORME DE TC DE TÓRAX
HALLAZGOS: Tubo endotraqueal con extremo distal a 41 mm sobre carina. Árbol tráqueo-bronquial principal permeable. Calcificaciones parietales aórticas. Grandes vasos mediastínicos de trayecto y calibre normal. Pulmones bien insuflados. Opacidad difusa y bilateral en vidrio esmerilado con engrosamiento del intersticio centrolobulillar hacia las bases. No evidente en estudio previo. Múltiples imágenes de enfisema centrolobulillar y paraseptal de predominio apical y bilateral. Panalización de predominio derecho posterior, sin variacion significativa respecto a examen previo. Mínimo derrame pleural derecho. Linfonodos mediastínicos aumentados de tamaño subcarinales y aortopulmonares de hasta 10 mm. Corazón de tamaño normal. Sonda enteral visble dentro de estómago. Via venosa subclavia izquierda con extremo en VCS.
IMPRESIÓN: Compromiso pulmonar difuso con patron predominante de vidrio esmerilado, el diagnostico diferencial incluye infección por germen oportunista y reacción a drogas. Enfisema pulmonar asociado a fibrosis, estable. Derrame pleural derecho. Ateromatosis calcica aortica.